TC DE TÓRAX
HALLAZGOS: Árbol traqueo-bronquial principal permeable. Han regresado parcialmente la alteraciones visualizadas en estudio anterior, particularmente los focos de condensación. Actualmente se observa banda densa residual, leve vidrio esmerilado y engrosamiento bronquial en el segmento lateral del lóbulo medio y língula, y densidades lineales irregulares periféricas bilaterales. Nódulo sólido de 7 mm en el lóbulo medio, sin cambios (imagen 81). Atelectasia parcial en la língula, sin cambios. Superficies pleurales y pericardio sin alteraciones. Corazón de tamaño normal. Grandes vasos mediastínicos de trayecto y calibre normales. Ateromatosis aórtica y tronco braquiocefálico. Disminución de tamaño de las adenopatías paratraqueales derechas e izquierdas de hasta 13 mm descritas en estudio previo, actualmente dentro de límites normales. Esqueleto torácico sin lesiones traumáticas ni infiltrativas evidentes. Cambios degenerativos a nivel de columna dorsal.
IMPRESIÓN: Regresión de los focos de condensación visualizados en estudio previo. Densidades lineales irregulares bibasales, residuales. Nódulo pulmonar derecho, de naturaleza indeterminada, sin cambios.